TC de tórax

Antecedentes clínicos:
Tumor mama izquierda BIRADS 5. No se cuenta con exámenes previos.

Hallazgos:
Vía aérea principal permeable. No se observa focos de condensación ni nódulos pulmonares. Superficie pleural lisa, no se observa derrame. Grandes vasos del mediastino permeables y de calibre conservado. Corazón de tamaño normal, no se observa derrame pericárdico. Adenopatías axilares y retropectorales izquierdas de hasta 15 mm. Adenopatías en cadena mamaria interna izquierda de hasta 6 mm. No se observa adenopatías hiliares o mediastínicas. En el cuadrante superoexterno de la mama izquierda se observa una lesión sólida de bordes lobulados de mayor densidad que en el resto del tejido glandular mamario, parcialmente delimitable, de aproximadamente 47 mm en su eje mayor en el plano axial. Muy pequeña hernia hiatal por deslizamiento. No se observa lesiones óseas traumáticas o destructivas.

Impresión diagnóstica:
Lesión sólida mamaria izquierda de aspecto neoplásico asociada a adenopatías axilares, retropectorales y de la cadena mamaria interna izquierdas.